Informe de TC de tórax
Hallazgos: Tráquea y bronquios principales permeables. En el parénquima pulmonar se observa un nódulo en el segmento ápico posterior del lóbulo superior izquierdo de 7 mm. y otro nódulo de 7.5 mm. en el segmento posterior del lóbulo superior derecho. No se observan focos de condensación ni signos de enfermedad intersticial. Opacidades lineales paravertebrales derechas, sin importancia patológica. En el lóbulo medio se aprecia un tenue aumento de densidad en vidrio esmerilado que pudiera corresponder a cambios inflamatorios del parénquima. En el mediastino los grandes tienen configuración y calibre normal. ateromatosis aórtica. Corazón de tamaño conservado. Linfonodos mediastínicos de tamaño normal.
Impresión: Dos nódulos pulmonares, uno a derecha y otro a izquierda de aspecto tomográfico indeterminado. Considerar control en tres meses para observar evolución.